Informe de TC de tórax

Hallazgos:
Examen técnicamente adecuado, con buena opacificación de la arteria pulmonar y sus ramas. Pequeño defecto de llene endoluminal en la rama arterial para el segmento basal lateral derecho, sugerente de trombo. No se observan otros defectos de llene en el árbol arterial pulmonar compatibles con trombos. Tronco de la arteria pulmonar de 29 mm de diámetro. Cámaras cardiacas de tamaño conservado, con relación VD/VI < 1. Grandes vasos mediastínicos sin alteraciones. No se observan linfonodos mediastínicos aumentados de tamaño. Superficies pleurales y pericardio sin alteraciones. Árbol traqueo-bronquial principal permeable. Opacidades parenquimatosas en banda de aspecto atelectásico bibasales. Opacidad en segmento basal posterior del LII asociado a signos de disminución de volumen. Leve derrame pleural bilateral. Esqueleto torácico sin lesiones traumáticas ni infiltrativas evidentes.

Impresión:
Signos sugerentes de tromboembolismo pulmonar de aspecto reciente en la rama para el segmento basal lateral del LID, sin sobrecarga de cavidades derechas. Opacidad parenquimatosa basal posterior izquierda, posiblemente atelectásica. Derrame pleural bilateral laminar.